Tomografía computada de tórax
Hallazgos: Árbol traqueo bronquial principal permeable. Pequeña banda atelectásica en la língula. Mínimo patrón reticular bibasal en zonas declives, con vidrio esmerilado en segmento basal posterior izquierdo, posiblemente cambios por hipoventilación. Nódulo de contornos poligonales de 5 mm en segmento basal anterior izquierdo (imagen 94). Superficies pleurales y pericardio sin alterdaciones. Aorta ascendente dilatada hasta 44 mm. No se observan linfonodos mediastinicos aumentados de tamaño. Esqueleto torácico sin alteraciones.
Impresión: No se demostró adenopatías torácicas. Banda atelectásica lingular. Nódulo pulmonar en LII de caracteristicas indeterminadas. Dilatación de aorta ascendente.